Informe de TC de tórax

Descripción de hallazgos:
Se logra adecuado contraste a nivel de arteria pulmonar y ramas segmentarias. No se observan defectos de llene sugerentes de trombos. Arteria pulmonar a nivel de la bifurcación de calibre normal, mide 20 mm. Corazón globalmente aumentado de tamaño, mayor en las cavidades derechas. Tras la administración de medio de contraste se identifica reflujo en vena cava inferior y venas hepáticas. En aurícula derecha se identifica un trombo intracavitario de 5 cm que rodea electrodo de marcapaso. Electrodos de marcapaso con extremo en ventrículo derecho. Derrame pericárdico que se distribuye principalmente anterior y receso superior. Árbol tráqueo-bronquial principal permeable. Leve engrosamiento bronquial bilateral. Grandes vasos mediastínicos de trayecto y calibre normal. Pulmones bien insuflados, sin imágenes de condensación. Opacidades reticulares bibasales aisladas. No se observa derrame pleural. No se observa linfonodos mediastínicos aumentados de tamaño.

Impresión diagnóstica:
Examen negativo para tromboembolismo pulmonar. Trombo intracavitario en aurícula derecha. Importante cardiomegalia global, mayor en las cavidades derechas. Derrame pericárdico.